Informe de TC de tórax
Hallazgos: Moderado a severo neumotórax derecho con leve desviación del mediastino hacia contralateral, que ha aumentado al correlacionar con radiografía previa. Atelectasia de gran parte del lóbulo inferior y de menor magnitud lóbulo medio y lóbulo superior, pasiva. Enfisema pulmonar centrolobulillar y paraseptal con bulas bilaterales de hasta 22 mm de diámetro. Leve derrame pleural derecho con densidad en rango líquido. Grandes vasos del mediastino de trayecto y calibre conservado. No se observan adenopatías hiliares o mediastínicas. Tubo de drenaje pleural derecho hacia anterior cercano al ápice, bien situado. Leve enfisema en las partes blandas de la pared torácica que se extiende hacia la región supraclavicular.
Impresión diagnóstica: Moderado-severo neumotórax derecho, mayor que en estudio anterior. Atelectasia pulmonar derecha secundaria. Leve derrame pleural derecho. Enfisema pulmonar y bulas bilaterales. Leve enfisema de la pared torácica derecha.